Hallazgos: Examen técnicamente adecuado, con buena opacificación de arteria pulmonar y sus ramas. No se observan defectos de llene en el árbol arterial pulmonar compatibles con trombos. El tronco de la arteria pulmonar mide 28 mm de diámetro. Corazón aumentado de tamaño a expensas del VI. Relación VD / VI < a 1. Grandes vasos mediastínicos sin alteraciones. Dispositivo tipo marcapasos en región pectoral izquierda, con electrodo principal subclavio izquierdo posicionado en VD y otros electrodos epipericárdicos. No se identifican linfonodos mediastínicos ni hiliares mayores de 10 mm. Pequeño nódulo subpleural de la pleura parietal de la língula (imagen 136), mide 6 mm, inespecífico. Superficie pericárdica sin alteraciones evidentes. Tráquea y bronquios principales permeables. Pequeña atelectasia subsegmentaria en el lóbulo superior derecho. No se observan focos de condensación pulmonar. Persisten de similar tamaño los nódulos pulmonares del segmento lateral del lóbulo medio (imagen 155) y del segmento basal lateral del lóbulo inferior izquierdo (imagen 218) y ya no es visible el nódulo pulmonar del segmento apicoposterior de lóbulo superior izquierdo. Se han hecho evidentes múltiples nódulos pulmonares bilaterales de densidad cálcica de hasta 4 mm. A modo ejemplo uno en el segmento lateral del lóbulo superior derecho (imagen 82) y otro en el segmento lateral del lóbulo medio (imagen 137). Esqueleto torácico sin lesiones traumáticas ni infiltrativas evidentes.
Impresión diagnóstica: Examen sin evidencia de tromboembolismo pulmonar. Corazón aumentado de tamaño a expensas del VI. Pequeño nódulo subpleural izquierdo, inespecífico. Nódulos pulmonares bilaterales calcificados, de naturaleza indeterminada. Similar tamaño de los nódulos pulmonares de aspecto específico, visibles en estudio previo.